Hallazgos:
Tráquea y bronquios principales permeables, con escasas secreciones. Divertículo traqueal de 4mm en aspecto posterolateral derecho de la tráquea. No se observa focos de condensación. Retículo bilateral de predominio subpleural, con gradiente apicobasal, asociado a numerosas bronquiolectasias y algunas bronquiectasias por tracción. No se observa panalización. Nódulo poligonal de 6 mm en el segmento anterior del lóbulo superior derecho (imagen 125). Otros nódulos pulmonares derechos calcificados, benignos. Grandes vasos mediastínicos de trayecto y calibre normal. Tronco de la arteria pulmonar mide 22 mm. Calcificaciones parietales en aorta y troncos supraaórticos, con algunas placas hipodensas en la aorta descendente. Leve dilatación de arterias bronquiales desde la aorta descendente proximal hasta 2,7 mm. No se observa derrame pleural. Linfonodo paratraqueal superior derecho de 13 mm y pequeño linfonodos hiliares de hasta 8 mm. Corazón de tamaño normal. No se observa derrame pericárdico. Esqueleto torácico sin lesiones traumáticas ni destructivas.

Impresión diagnóstica:
Enfermedad pulmonar difusa con fibrosis, con patrón de posible UIP. Pequeñas adenopatías mediastínica derecha e hiliares bilaterales. Pequeño nódulo pulmonar de lóbulo superior derecho, de naturaleza indeterminada. Ateromatosis aortica y de troncos supraaórticos.